TC de tórax

Hallazgos:
Árbol traqueo-bronquial principal permeable. Pulmones adecuadamente insuflados, sin imágenes de condensación. Se identifica un pequeño nódulo paracisural de 3 mm en el segmento superior del LID, inespecífico. Algunas atelectasias subsegmentarias bibasales. Superficies pleurales y pericardio sin alteraciones. Corazón de tamaño normal. Grandes vasos mediastínicos de trayecto y calibre normales. No se observan linfonodos mediastínicos aumentados de tamaño. Esqueleto torácico sin lesiones traumáticas ni infiltrativas evidentes. Incidentalmente se identifica elemento de densidad ósea en el fondo gástrico. Nefrolitiasis no obstructiva derecha.

Impresión:
Examen sin hallazgos patológicos.